Informe de TC de tórax
Hallazgos: Árbol tráqueo-bronquial principal permeable. Grandes vasos mediastínicos de trayecto y calibre normal. Pulmones bien insuflados, sin imágenes de condensación. Masa quística lobulada, paracardíaca, bien delimitada, de pared definida, que realza con el medio de contraste, sin calcificaciones, de aproximadamente 9 x 6 mm en sus ejes mayores. Contacta la pared libre del ventrículo izquierdo y produce leve efecto de masa sobre este. Se asocia a pérdida de visualización de los bronquios para el segmento lingular inferior, tapones mucosos distales y atelectasia. No se observa derrame pleural. No se observa linfonodos mediastínicos aumentados de tamaño. Corazón de tamaño normal.
Impresión: Quiste paracardíaco izquierdo. En los diagnósticos diferenciales considerar lesión congénita (quiste broncogénico o celómico) vs quiste hidatídico.